INFORME DE TC DE TÓRAX

DESCRIPCIÓN DE HALLAZGOS:
Traquea y bronquios fuentes permeables. Masa pulmonar sólida con áreas de menor densidad en su interior y una calcificación puntiforme, de bordes algo lobulados, que mide aproximadamente 52 x 47 x 40 mm, ubicada en el lóbulo inferior izquierdo, en contacto con la cisura mayor, que produce fenómenos atelectásicos hacia distal y se asocia a pérdida de representación de las estructuras bronco-vasculares adyacentes. Pequeños nódulos pulmonares bilaterales de hasta 4 mm. Fenómenos atelectásicos en lóbulo inferior derecho. Leve derrame pleural izquierdo. Grandes vasos mediastínicos de calibre conservado, con calcificaciones parietales en el arco aórtico y aorta descendente. Corazón de tamaño normal. Calcificaciones en arterias coronarias. Linfonodos mediastínicos subcarinales y retrocrurales derechos de hasta 7 mm. Pequeña hernia hiatal por deslizamiento. Imágenes líticas costales bilaterales, con una masa de partes blandas en relación a 7º arco costal derecho y lesión lítica que compromete gran parte del cuerpo vertebral T11.

IMPRESIÓN DIAGNÓSTICA:
Masa pulmonar del lóbulo inferior izquierdo de aspecto neoplásico. Leve derrame pleural izquierdo. Pequeños nódulos pulmonares bilaterales de naturaleza indeterminada. Lesiones líticas del esqueleto torácico, compatibles con implantes secundarios. Ateromatosis cálcica aórtica y de arterias coronarias.